TOMOGRAFÍA COMPUTADA DE TÓRAX
DESCRIPCIÓN DE HALLAZGOS: Vía aérea central permeable. No se observa focos de condensación ni nódulos sospechosos. Superficies pleurales sin alteraciones. Corazón de tamaño normal. No se observa derrame pericárdico. Grandes vasos mediastínicos de trayecto calibre normal. No se observa adenopatías mediastínicas, hiliares ni axilares. Tampoco hay evidencia de lesiones óseas traumáticas ni destructivas.
IMPRESIÓN: Examen sin hallazgos patológicos.